Informe de TC de tórax

Antecedentes:
Obs tromboembolismo pulmonar. Hipertensión pulmonar. Insuficiencia cardiaca.

Hallazgos:
Tráquea y bronquios permeables, de calibre conservado. Leve engrosamiento bronquial bilateral. Opacidades en vidrio esmerilado bilateral, mayor izquierda, con patrón en empedrado que predominan en la regiones superiores. Derrame pleural bilateral, levemente mayor derecha y atelectasia pasiva en los lóbulos inferiores asociado al derrame. Aorta torácica de calibre y trayecto normal, con placas de ateroma en el cayado y aorta descendente. Tronco de la arteria pulmonar de calibre normal. En el territorio vascular no se observan defectos de llene que sugieran tromboembolismo. Corazón con prominencia de las cavidades derechas, particularmente la aurícula. Linfonodos mediastínicos aumentados de tamaño, de hasta 12 mm de diámetro. Tiroides levemente aumentada de volumen. No se identifican lesiones óseas.

Impresión diagnóstica:
Examen sin hallazgos sugerentes de tromboembolismo pulmonar. Derrame pleural bilateral y atelectasia pasiva en los lóbulos inferiores. Los focos de vidrio esmerilado bilateral pueden estar en contexto de un compromiso inflamatorio-infeccioso o un edema pulmonar. Adenopatías mediastínicas ¿reactivas?. Se sugiere considerar control.